Informe de TC de tórax

Descripción de hallazgos:
Ateromatosis cálcica del cayado aórtico, aorta descendente y de vasos supraaórticos. Aorta torácica permeable. Leve dilatación de aorta descendente proximal hasta 32 mm. Tronco de la arteria pulmonar normal, mide 20 mm de diámetro. Corazón de tamaño normal. En el infundíbulo del VD, en fase venosa, se observa un nódulo hipodenso de 18 x 11 mm, que impresiona intramiocárdico. No se observa derrame pericárdico. Linfonodos mediastínicos de tamaño normal. Tráquea y bronquios principales de calibre normal y permeable. Engrosamiento parietal bronquial difuso de predominio basal. Extenso enfisema paraseptal y centrolobulillar, simétrico, con bulas de hasta 6 cm en regiones apicales. Hipodensidad del parénquima del lóbulo inferior izquierdo, con severa disminución de sus estructuras vasculares. Masa extrapulmonar intratorácica, ubicada en la base izquierda, que desplaza estructuras del lóbulo inferior derecho hacia anterior, mide 11 x 7 x 10 cm, presenta calcificaciones gruesas extensas. Se observa respeto de la pleura parietal, sin invasión hacia las estructuras circundantes. Varios nódulos sólidos de hasta 6 mm en todos los lóbulos (imagen 61, 86, 100, 102, 148, 163, 180, 217, 259, 266, 284), la mayoría no presente en estudio previo; los nódulos pulmonares derechos han aumentado de tamaño. No se observa otros engrosamientos pleurales, calcificaciones ni derrame. Esqueleto torácico con fractura por aplastamiento de T7, ya informada en exámenes recientes, con componente de partes blandas que se extiende al canal raquídeo. Pequeño nódulo hipodenso tiroideo izquierdo de 6 mm.

Impresión:
Múltiples nódulos pulmonares bilaterales, la mayoría no presentes en examen previo o de mayor tamaño. Enfisema pulmonar buloso severo. Masa pleural basal izquierda, sin cambios. Nódulo miocárdica infundibular del VD. Ateromatosis aórtica y de vasos supraaórticos. Signos de bronquiolitis constrictiva en lóbulo inferior izquierdo. Fractura con componente de partes blandas del cuerpo vertebral T7 según lo descrito.